TC de tórax
Hallazgos: Adecuado contraste de arteria pulmonar y ramas segmentarias. No se observa defectos de llene sugerentes de trombos. Arteria pulmonar mide 19 mm en el tronco. Corazón aumentado de tamaño, sin desviación de septo y con relación VD/VI menor a 1. Aorta permeable y de calibre normal, con placas de ateroma parietales calcificadas. Árbol tráqueo-bronquial principal permeable. No se observa focos de condensación. Tenues opacidades en los segmentos posteriores de los campos pulmonares, de aspecto hipoventilatorio. No se observa derrame pleural, neumotórax ni linfonodos mediastínicos aumentados de tamaño.
Impresión: Examen sin evidencias de tromboembolismo pulmonar. Cardiomegalia. Ateromatosis cálcica aórtica.